Tomografía computada de tórax
Hallazgos: Vía aérea principal permeable. Cambios postquirúrgicos del lóbulo superior derecho. Aumento de tamaño y número de los nódulos y masas pulmonares . A modo de ejemplo, la lesión de mayor tamaño del lóbulo inferior derecho mide 44 mm (previamente 39 mm) y han aparecido pequeños nuevos nódulos en el segmento anteromedial del lóbulo inferior izquierdo. No se observa derrame pleural. Corazón de tamaño normal. Grandes vasos mediastínicos de calibre y trayecto normal. Adenopatía de la cadena mamaria interna derecha de 4 mm, sin cambios. Reservorio de quimioterapia en plano subcutáneo de la región pectoral izquierda, con extremo distal en aurícula derecha. No se observan lesiones óseas traumáticas ni destructivas.
Impresión diagnóstica: Aumento del número y tamaño de las implantes secundarios del primario conocido. Resto del estudio sin cambios significativos que consignar.